Tomografía computada de tórax

Hallazgos:
Arbol tráqueo-bronquial principal permeable. No se obseva focos de condensación. Algunos nódulos pulmonares bilaterales, el mayor de 4 mm en el segmento lingular inferior. Pequeña imagen quistica de 7 mm de diametro mayor a nivel del segmento apical superior derecho. Superficies pleurales y pericardio sin alteraciones. Corazón de tamaño normal. Pequeñas calcificaciones en arterias coronarias. Grandes vasos mediastínicos de trayecto y calibre conservados, con algunas placas de ateroma parcialmente calcificadas aórticas. No se observan linfonodos mediastínicos aumentados de tamaño. Esqueleto torácico sin lesiones.

Impresión:
Pequeños nódulos pulmonares bilaterales de naturaleza indeterminada. Ateromatosis cálcica aórtica y de arterias coronarias.